TC de tórax
Hallazgos: Árbol traqueo bronquial principal permeable. Persisten estables las opacidades reticulares subpleurales bilaterales de predominio superior y en bases. En los lóbulos inferiores también se aprecia estabilidad de las áreas fibrosis peribroncovascular determinado por bronquiectasias y bronquiolectasias por tracción y asociado a vidrio esmerilado, que son levemente mayores a derecha. No se ha agregado panalización. No se observa focos de condensación ni nódulos pulmonares sospechosos. Enfisema paraseptal leve, estable.. No se identifica derrame pleural ni pericárdico. Corazón de tamaño normal. Grandes vasos mediastínicos de trayecto y calibre normal. El tronco de la arteria pulmonar mide 27 mm. Placas ateromatosas aórticas y en vasos supraaórticos. Trombosis venosa crónica de la ventana yugular interna derecha con colaterales en el hemitórax izquierdo. Adenopatias hiliares derechas y subcarinal, sin cambios. No se observan lesiones infiltrativas en esqueleto torácico.
Impresión: Control de cáncer de colon, sin evidencias de diseminación al tórax. Enfermedad pulmonar intersticial difusa con elementos de fibrosis, estable respecto a estudio previo. Resto del estudio sin nuevos hallazgos.